Antecedentes:
Control neumotórax. Obs Blebs.

Descripción de hallazgos:
Tráquea y bronquios permeables. Bulas pulmonares en el lóbulo superior izquierdo, la mayor de ellas de 31 mm. Imágenes de enfisema subpleural en el segmento anterior del lóbulo superior izquierdo y posteriores en el lóbulo inferior izquierdo. Lesión quística enfisematosa en el lóbulo inferior derecho de 7,5 cm y otras adyacentes de menor tamaño. No se observan neumotórax o derrame pleural. No se observan focos de condensación o nódulos mayores de 5 mm. Superficies pleurales normales. Aorta torácica y arteria pulmonar de calibre conservado. Placas de calcio en arterias coronarias. Corazón de tamaño normal. Estructura ósea sin lesiones.

Impresión diagnóstica:
Bulas pulmonares bilaterales.